Hallazgos: Aorta y arteria pulmonar de calibre normales. No hay adenopatías mediastínica, axilares ni supraclaviculares. En la pared torácica antero-superior derecha se ve una lesión sólida, subcutánea de 26 mm. Traquea y bronquios principales permeables. Bandas parenquimatosas atelectásicas en las bases pulmonares, no hay áreas de condensación, nódulos ni signos de compromiso intersticial. No se demuestra derrame pericárdico. Minimo derrame pleural bilateral. Esófago torácico de características normales. En la región epigástrica se ven imágenes sólidas subcutáneas (2) de 2 y 4 cm.
Impresión: Estudio intratorácico sin hallazgos patológicos. Lesiones subcutáneas en la pared torácica antero-superior derecha y región epigástrica.